Descripción de hallazgos: Árbol traqueo-bronquial principal permeable. Traqueocele posterior derecho. Atelectasias subsegmentarias bibasales. Pequeño foco de contusión pulmonar en el segmento basal posterior del lóbulo inferior izquierdo en relación a 8vo y 9no arcos costales posteriores. No se identifican nódulos sospechosos. Leve hemotórax basal izquierdo. No se identifica neumotórax. Corazón de tamaño normal. Pericardio sin alteraciones Grandes vasos mediastínicos de trayecto y calibre normales. No se observan linfonodos mediastínicos aumentados de tamaño. Fracturas del 5to y 6to arco costal anterior izquierdo. Fracturas del 7mo al 12vo arcos costales posteriores. Destaca que de la 7ma a 9na son conminutas, con fracturas en 2 partes tanto en el cuello como en el arco costal posterior y se encuentran desplazadas. Fracturas no desplazadas de apofisis espinosas de T5 a T10.
Impresión: Focos de contusión pulmonar basales izquierdos. Fracturas costales izquierdas según lo descrito, tres al menos (7ma a 9na) en dos puntos, desplazadas y conminutas, sugerentes de tórax volante. Leve hemotórax basal izquierdo. Fracturas no desplazadas de apofisis espinosas de T5 a T10.